Informe de TC de tórax
Hallazgos: Vía aérea proximal permeable, con engrosamiento difuso de las paredes bronquiales y algunos tapones mucosos de la vía distal en los lóbulos inferiores. Atelectasia segmentaria inferior lingular. No se observa condensaciones ni nódulos de morfología sospechosa. Mínimo retículo periférico bilateral y algunas bandas parenquimatosas, con aisladas bronquiolectasias, sin cambios significativos. Leve enfisema paraseptal. Aorta torácica elongada y dilatada, mide 41 mm la porción ascendente, presenta placas ateromatosas calcificadas en todos los segmentos, especialmente en el arco. Corazón de tamaño normal. Calcificaciones en arterias coronarias. Área septo apical de reemplazo adiposo en la pared del VI, concordante con secuela de infarto. No se observa derrame pericárdico. Linfonodos mediastínicos normales. Hernia hiatal por deslizamiento. No se observa lesiones óseas destructivas.
Impresión: Leve retículo periférico bilateral, estable. Dilatación de aorta ascendente. Ateromatosis aortocoronaria. Secuela infarto septo distal del VI. Hernia hiatal.